TC DE TÓRAX
HALLAZGOS: Adecuada opacidad de arterias pulmonares y de sus ramas. No se identifican defectos de llene en árbol arterial pulmonar sugerentes de trombos. El tronco de la arteria pulmonar de calibre normal, que mide 22 mm. Corazón de tamaño normal. En relación VD/VI menor a 1. Aorta torácica de calibre normal. Árbol traqueobronquial principal permeable. Pequeñas opacidades en vidrio esmerilado subpleural en el aspecto posterior de ambos lóbulos inferiores, hipoventilatorias. No se identifica derrame pleural ni pericárdico. No se observan focos de condensación ni nódulos pulmonares de aspecto sospechoso. No visualizo linfonodos mediastínicos aumentados de tamaño. Esqueleto torácico sin lesiones óseas de aspecto agresivo.
IMPRESIÓN: Examen negativo para tromboembolismo pulmonar.